Tomografía computada de tórax
Descripción de hallazgos: Árbol traqueo bronquial principal permeable. Cánula de traqueostomía bien posicionada. Han disminuido las opacidades en vidrio esmerilado parcheadas bilaterales. Aparición de extenso foco de condensación que compromete el lóbulo superior izquierdo. Enfermedad pulmonar intersticial caracterizado por engrosamiento septal inter e intralobulillar, de distribución periférica, , asociado a bronquiectasias y bronquiolectasias por tracción. No se observa panal. Derrame pleural laminar izquierdo. Corazón de tamaño aumentado. No se observa derrame pericárdico. Calcificación del anillo mitral. Grandes vasos mediastínicos de trayecto y calibre normales. Ateromatosis cálcica de la aorta, troncos supraaórticos y arterias coronarias. Adenopatías mediastínicas, paratraqueales, paraaórticas, subcarinales de hasta 12 mm, sin cambios significativos. Esqueleto torácico sin lesiones traumáticas ni destructivas. Sonda enteral avanzada en estómago.
Impresión diagnóstica: Foco de condensación en el lóbulo superior izquierdo, que puede ser de origen inflamatorio - Infeccioso o corresponder a exacerbación de su enfermedad. Signos de enfermedad pulmonar intersticial difusa, con elementos de fibrosis. Derrame pleural laminar izquierdo. Cardiomegalia. Ateromatosis aortocoronaria y troncos supraaórticos.